TC de tórax
Hallazgos: Tráquea y bronquios permeables, de calibre conservado. Enfisema pulmonar centrolobulillar y paraseptal mayor en los lóbulos superiores. Aumento de densidad en vidrio esmerilado y reticulado periférico bilateral, mayores en las regiones basales, en esta última zona se asocian a panalización, lo que es más destacado en el pulmón derecho. No se observan focos de condensación ni nódulos mayores de 3 mm. Tenue aumento de densidad en vidrio esmerilado en los lóbulos superiores, mayor en el lado izquierdo. No se observa derrame pleural. La aorta ascendente mide 45 mm de la aorta descendente 30 mm. El tronco de la arteria pulmonar mide 25 mm. Ateroesclerosis aórtica y de arterias coronarias. Corazón de tamaño normal. Pericardio sin alteraciones. Linfonodos mediastínicos levemente aumentados de tamaño.
Impresión: Signos de enfermedad pulmonar intersticial difusa fibrosa con patrón UIP. Enfisema pulmonar. Las opacidades en vidrio esmerilado puede estar en el contexto de una enfermedad intersticial o corresponder a cambios inflamatorios subyacentes. Ateroesclerosis aórtica y de arterias coronarias. Aumento de calibre de la aorta ascendente.